TC de tórax
Hallazgos: Árbol tráqueo-bronquial principal permeable. Pulmones adecuadamente insuflados, sin imágenes de condensación ni nódulos sospechosos. Grandes vasos mediastínicos de calibre y trayecto habitual. Corazón de tamaño normal. Superficies pleurales y pericardio sin alteraciones. No se observa derrame pleural. No se observa adenopatías mediastínicas. Esqueleto torácico sin lesiones traumáticas ni infiltrativas.
Impresión: Examen sin hallazgos de significado patológico.